TC de tórax
Hallazgos: Arbol traqueo-bronquial principal permeable. Signos de hiperinsuflación pulmonar. Engrosamiento en las paredes bronquiales, asociado a algunas bronquiectasias basales derechas. Enfisema paraseptal y en menor medida centrolobulillar de ambos lóbulos superiores. Opacidad pleural-parenquimatosa apical derecha de aspecto residual. Imagen nodular mal definida con bronquiolectasias de aspecto residual en el segmento basal lateral del lóbulo inferior derecho. No se observan imágenes de condensación ni nódulos mayores a 7 mm. Opacidades reticulares y leve virio esmerilado periférico bilateral. Superficies pleurales y pericardio sin alteraciones. Corazón de tamaño normal. Calcificaciones en el anillo de la válvula mitral, Calcificaciones parietales aórticas. Grandes vasos mediastínicos de trayecto y calibre normal. El tronco de la arteria pulmonar mide 23 mm. Presencia de linfonodos hiliares derechos calcificados. No se observan linfonodos mediastínicos aumentados de tamaño. Esqueleto torácico sin lesiones.
Impresión: Enfisema pulmonar. Signos de enfermedad pulmonar intersticial asociada al tabaco. Ateromatosis aórtica.